TC de tórax
Hallazgos: Arbol traqueobronquial principal permeable. Pulmones regularmente insuflados. No se identifican focos de condensación. Nódulo pulmonar paracisural izquierdo de 4 mm (imagen 150), sin cambios. Nódulo calcificado de 7 mm en el segmento basal lateral del lóbulo inferior izquierdo. Persiste opacidad nodular de 5 mm, (imagen 185) en vidrio esmerilado en el segmento basal posterior del lóbulo inferior izquierdo y nódulo en el segmento basal lateral del lóbulo inferior izquierdo (imagen 179), sin variaciones respecto al examen previo. Imágenes quísticas pulmonares bilaterales de hasta 15 mm, sin cambios. Superficies pleurales sin alteraciones. Corazón de tamaño normal. Pericardio sin alteraciones. Grandes vasos mediastínicos de trayecto y calibre conservados. Placas de ateroma calcificadas en el arco aórtico. No se identifican linfonodos mediastínicos aumentados de tamaño. Linfonodo parcialmente calcificado hiliar derecho. Esqueleto torácico sin alteraciones.
Impresión: Control de nódulos pulmonares y opacidad en vidrio esmerilado, sin cambios significativos respecto a estudio previo. Quistes pulmonares bilaterales sin cambios.